Tomografía computada de tórax
Hallazgos: En el espacio prevascular, la masa sólida de 50 x 50 x 36 mm., de bordes definidos, realza en forma homogénea con el contraste, su densidad pasa de 30 a 67 UH, sin demostrarse area quisticas ni de necrosis. Nótese ausencia de componente adiposo o calcificado. Dicha masa contacta el receso anterosuperior del pericardio y la aorta ascendente, pero mantiene un plano adiposo neto de clivaje con dichas estructuras. Arbol tráqueo bronquial principal permeable. Persiste extensa bronquiolitis , leve enfisema y finas atelectasias basales. No se identifican imágenes de condensación. Nódulos pulmonares descritos sin variación. No se identifica derrame pleural ni neumotórax. Múltiples linfonodos mediastínicos e hiliares de menos de 10 mm., algunos con calcificaciones. Grandes vasos mediastínicos de trayecto y calibre normales. Algunas calcificaciones parietales de la aorta. Corazón de tamaño normal, sin derrame pericárdico.
Impresión: Masa sólida no invasiva del mediastino antero superior, como primera posibilidad plantea timoma. Nódulos pulmonares indeterminados. Resto sin variación.